Hallazgos:
Vía aérea principal permeable. No se observa focos de condensación ni nódulos pulmonares sospechosos. Pequeños nódulos calcificados bilaterales, mayores en el lóbulo superior derecho, benignos. Tenues densidades centrolobulillares en vidrio esmerilado en los lóbulos superiores, que pueden estar en relación con hábito tabáquico. Leve enfisema pulmonar paraseptal apical. No se observa derrame pleural. Grandes vasos mediastínicos de calibre normal. Calcificaciones parietales aórticas y en troncos supraaórticos. Corazón de tamaño normal. No se observa derrame pericárdico. Linfonodos mediastínicos de tamaño normal. Presencia de escaso tejido tímico en el mediastino anterior, posiblemente hiperplasia. Esqueleto torácico sin lesiones destructivas.

Impresión:
Leve enfisema pulmonar. Ateromatosis aórtica.